Informe de TC de tórax

Antecedentes:
Sepsis de foco no precisado. Neoplasia renal metastásica.

Descripción de hallazgos:
Tráquea y bronquios permeables. Ascenso del hemidiafragma derecho. Atelectasias en ambos lóbulos inferiores y lóbulo medio, asociado leve derrame pleural bilateral. No se observan focos de relleno alveolar en otras localizaciones ni signos inflamatorios de la vía aérea distal. Aorta torácica de trayecto y calibre conservado. Aumento de calibre de arteria pulmonar, mide 35 mm. Placas de ateroma en la pared aórtica. Arteria subclavia derecha aberrante como variante. Corazón de tamaño normal. Adenopatías hiliares izquierdas. Nódulo de 2,7 cm en relación a la bifurcación de los bronquios para los segmentos basales del lóbulo inferior izquierdo. No se observan lesiones óseas destructivas o infiltrativas. Nódulo de la pared torácica de aspecto secundario, algunos de ellos intermusculares, otros subpleurales y uno en la mama derecha.

Impresión diagnóstica:
Ascenso del diafragma derecho. Atelectasias basales bilaterales. Leve derrame pleural bilateral. Metástasis ganglionar hiliar y segmentaria izquierda. Metástasis de pared torácica.